TOMOGRAFÍA COMPUTADA DE TÓRAX

HALLAZGOS:
Se obtiene adecuado contraste a nivel de arteria pulmonar. No se identifican defecto de llene endoluminales en arteria pulmonar y sus ramas segmentarias compatible con trombo embolismo pulmonar. Existe una dilatación del tronco de la arteria pulmonar de hasta 37 mm de diámetro máximo, con una relación ventrículo derecho, ventrículo izquierdo menor a 1. Aorta y tronco arteriales supra aórticos de calibre normal y permeables. Corazón aumentado de tamaño. No se observa derrame pericárdico. Persiste las extensas áreas de condensación pulmonar bilateral. Sin embargo estas han cambiado de configuración y densidad, apreciandose desaparición de algunos y aparición de otros nuevos Derrame pleural laminar a izquierda y de leve cuantía a derecha. Tubo endotraqueal con su extremo distal a 4 cm de la carina. Sonda enteral con su extremo distal en estómago. Vía venosa central yugular izquierda con su extremo distal en vena cava superior.

IMPRESIÓN:
Examen negativo para tromboembolismo pulmonar. Persiste las áreas de consolidación pulmonar bilateral con aparición de nuevas lesiones y rápida desaparición de otras. En el diagnostico diferencial de focos de condensación de rápida evolución cabe mencionar hemorragia alveolar, neumonia eosinófila y edema. Signos de hiper tensión pulmonar. Leve derrame pleural derecho y laminar a izquierda.